Informe de TC de tórax

Descripción de hallazgos:
Se logra adecuada opacificación de la arteria pulmonar y de ramas principales, no identificando defectos de llene. En particular las ramas que anteriormente se mostraban trombosadas , actualmente tienen buen calibre y están permeables. El tronco de la arteria pulmonar mide 26 mm. La relacion VD/VI es mayor a 1. Fenómenos hipoventilatorios bibasales. Árbol tráqueo-bronquial principal permeable. Engrosamiento difuso de paredes bronquiales. Atenuación homogénea del parenquima pulmonar. Grandes vasos mediastínicos de trayecto y calibre normal, permeables. Venas pulmonares permeables, drenan de forma habitual hacia la AI. No se observa derrame pleural. No se observa linfonodos mediastínicos aumentados de tamaño.

Impresión:
Sin evidencia de tromboembolismo pulmonar. Signos de sobrecarga ventricular derecha.